TC de tórax
Descripción de hallazgos: Árbol traqueo-bronquial principal permeable. No se observan imágenes de condensación. Nódulo poligonal de 4 mm en el segmento apical del lóbulo superior derecho (94) y otro del mismo tamaño en el segmento posterior (119), de aspecto benigno. Algunos granulomas calcificados. Atelectasias lineales en ambos segmentos posteriores de los lóbulos inferiores. Superficie pleural y pericardio sin alteraciones. Crecimiento de aurícula izquierda e hipertrofia ventricular izquierda. Engrosamiento de la válvula mitral. Grandes vasos mediastínicos de calibre y trayecto conservado. Placas ateromatosas calcificadas en el arco aórtico y aorta descendente. No se observan adenopatías mediastínicas. Linfonodo hiliar derecho calcificado. Nódulos tiroideos bilaterales. Nódulo mamario izquierdo de 30 x 20 mm, de bordes lobulados. Lesiones osteolíticas en columna dorsal y escápula derecha sugerentes de lesiones secundarias.
Impresión diagnóstica: Nódulo mamario izquierdo. Lesiones osteolíticas en esqueleto torácico, que pueden corresponder a lesiones secundarias. Cardiomegalia. Valvulopatía mitral. Nódulos tiroideos bilaterales. Ateromatosis aórtica.